Hallazgos:
Árbol traqueo-bronquial principal permeable. Pulmones adecuadamente insuflados, sin imágenes de condensación ni nódulos. Superficies pleurales y pericardio sin alteraciones. Corazón de tamaño normal. Grandes vasos mediastínicos de trayecto y calibre normales. No se observan linfonodos mediastínicos aumentados de tamaño. Esqueleto torácico sin lesiones traumáticas evidentes. Espondilosis dorsolumbar de leve. Incidentalmente se identifica una litiasis renal derecha no obstructiva de 3 mm. y 655 U.

Impresión diagnóstica:
Litiasis renal derecha no obstructiva. Mínimos cambios degenerativos de la columna dorsolumbar. Resto del examen sin hallazgos patológicos.